TC de tórax

Hallazgos:
Árbol tráqueo-bronquial principal permeable. Grandes vasos mediastínicos de trayecto y calibre normal. Aorta toracica y segmentos visibles de aorta abdominal sin alteraciones. Pulmones bien insuflados, opacidades subpleurales del pulmon derecho, y base pulmonar izquierda que impresionan a fenómenos hipoventilatorios. No se observa derrame pleural. No se observa linfonodos mediastínicos aumentados de tamaño. Corazón de tamaño normal. No hay derrame pericardico.

Impresión:
Examen sin hallazgos sugerentes de lesión aortica.